Tomografía computada de tórax
Hallazgos: Enfisema centrolobulillar difuso. Lesión quística de 13 mm de diámetro en el segmento anterior del lóbulo superior derecho, de pared irregular, con engrosamiento asimétrico. Leve engrosamiento bronquial en el segmento anterior del lóbulo superior izquierdo. Pequeña condensación subpleural en el segmento lateral del lóbulo inferior derecho. No se observa derrame pleural. Grandes vasos de configuración normal. La aorta ascendente mide 37 mm y la aorta descendente 28 mm. El tronco de la arteria pulmonar principal mide 29 mm. Corazón de tamaño normal. Pericardio normal. Linfonodos mediastínicos sin alteración.
Impresión: Moderado a severo enfisema pulmonar. Lesión quística de pared engrosada en el segmento anterior del lóbulo superior derecho. Se sugiere controlar.